TC de tórax
Hallazgos: Tráquea y bronquios fuentes de calibre conservado, permeables. Pequeño divertículo traqueal dependiente de la pared posterolateral derecha, que mide 12 X 15 mm en sus diámetros axiales. Linfonodos mediastínicos paratraqueales, subcarinales y paraaorticos aumentados de tamaño Corazón de tamaño normal. Aorta torácica de calibre conservado con placas ateromatosas calcificadas. Discreta dilatación fusiforme del segmento toracoabdominal de la aorta descendente, alcanzando un diámetro de aproximadamente 3,4 cm. Tronco de arteria pulmonar de aspecto prominente, alcanza 37 mm en su diámetro transverso. Enfermedad pulmonar difusa, caracterizado por extensas áreas de opacidades en vidrio esmerilado parcheadas, con reticulación y bronquioloectasias por tracción, intercaladas con áreas de menor atenuación de distribución lobular, que constituyen un patrón de atenuación en mosaico, identificándose algunas opacidades centrolobulillares y formaciones quísticas aisladas de predominio en segmentos inferiores, la mayor alcanza 17 mm en el segmento posterobasal del lóbulo inferior derecho No se observan áreas de panal, nódulos, ni focos de condensación. No hay signos de derrrame pleural ni neumotórax